TC de tórax

Hallazgos:
Se compara con TAC previo del 27.11.09. Persisten las dos pequeñas imágenes nodulares en el plano cisural del pulmón derecho, no mayores de 3 mm de diámetro. No presentan variaciones con respecto a examen previo. No han aparecido otros nódulos pulmonares. El árbol traqueo bronquial principal se observa permeable. Las estructuras vasculares mediastínicas no presentan alteraciones. No observo linfonodos mediastínicos aumentados de tamaño. Remanente tímico en mediastino anterior.

Impresión:
Pequeños nódulos pulmonares sin cambios con respecto a exámenes previos.